Tomografía computada de tórax
Hallazgos: Tráquea y bronquios permeables de calibre normal. Parénquima pulmonar de estructura normal, sin nódulos sospechosos. Granuloma calcificado en el lóbulo inferior izquierdo. Superficies pleurales normales. Ascenso del hemidiafragma derecho. Grandes vasos de trayecto y calibre normal. Corazón de tamaño normal. Linfonodos mediastínicos sin alteraciones.
Impresión: Examen sin hallazgos sugerentes de diseminación secundaria intratorácica.